Tomografía computada de tórax

Hallazgos:
Examen técnicamente adecuado, con buena opacificación de la arteria pulmonar y sus ramas. En control actual no se observan defectos de llene en el árbol arterial pulmonar compatibles con trombos. En particular no se identifican los defectos de llene visualizados previamente en las ramas segmentarias del pulmón derecho. Tronco de la arteria pulmonar de 30 mm de diámetro. Cámaras cardiacas de tamaño conservado, con relación VD/VI < 1. Grandes vasos mediastínicos sin alteraciones. Ateromatosis parcialmente calcificada del arco y porción descendente de la aorta torácica. No se observa linfonodos mediastínicos aumentados de tamaño. Superficies pleurales y pericardio sin alteraciones. Árbol traqueo-bronquial principal permeable. No se observan imágenes de condensación ni nódulos sospechosos. Finas bandas atelectásicas bibasales. Esqueleto torácico sin lesiones infiltrativas evidentes. Resto del examen no muestra cambios significativos que consignar.

Impresión:
Examen actual sin evidencias de tromboembolismo pulmonar agudo. Signos de repermeabilización de los defectos de llene del árbol arterial pulmonar visualizados en estudio previo. Ateromatosis aórtica.